Tomografía computada de tórax

Hallazgos:
Adquisición en espiración. Árbol traqueo-bronquial principal permeable. Nódulos y masas pulmonares, de distribución al azar, los mayores de hasta 37 mm en el segmento basal posterior del lóbulo inferior derecho, una de ellas contactando la pleura a nivel del seno costofrénico posterior, sin cambios significativos. Engrosamiento septal en lóbulo inferior derecho, de menor cuantía. Masa hiliar derecha de 70 x 40 mm, que se extiende al mediastino, improntando la tráquea, bronquio fuente derecho y posiblemente estructuras vasculares a este nivel. Comprime bronquios para el lóbulo superior derecho y lóbulo medio provocando atelectasias parciales de estos lóbulos, sin cambios significativos. Esta masa presenta leve menor tamaño, no significativo. Corazón de tamaño normal. Pericardio sin alteraciones Aorta de trayecto y calibre conservado, con placas de ateroma. Pleura derecha engrosada, en forma irregular y nodular. No se observa derrame pleural significativo. Comglomerado de adenopatías subcarinales, en cadena mamaria interna izquierda y retrocrurales, sin cambios significativos. Nódulos en el tejido adiposo paracardíaco izquierdo, de leve mayor tamaño. Lesión lítica en el cuerpo vertebral de T11 asociado a fractura del arco posterior costal adyacente. Nódulo omental de 36 mm. Reservorio de quimioterapia pectoral derecho con extremo en vena cava superior.

Impresión:
Compromiso secundario pulmonar bilateral, pleural derecho y mediastínico según lo descrito.